Informe de TC de tórax
Hallazgos: Árbol traqueo-bronquial principal permeable. Pulmones sin imágenes de condensación ni nódulos sospechosos. Persiste pequeña cantidad de líquido pleural en el receso cardiofrénico derecho en bolsillo de similar tamaño. Corazón de tamaño normal. Pericardio sin alteraciones Grandes vasos mediastínicos de trayecto y calibre normales. No se observan linfonodos mediastínicos aumentados de tamaño. Esqueleto torácico sin lesiones traumáticas ni destructivas. Lesión renal derecha predominantemente sólida, heterogénea, parcialmente exofítica, de bordes poco definidos, que mide aproximadamente 25 x 33 mm. Lesión focal hepática hipodensa de 28 mm en el segmento IV.
Impresión: Pequeña cantidad de derrame pleural derecho, sin cambios significativos. Masa renal derecha y lesión focal hepática, que se sugiere estudiar dirigidamente.